Hallazgos:
Adecuado contraste a nivel de la arteria pulmonar y las ramas segmentarias. Disminución de calibre y trombosis completa de ramas para el lóbulo medio. Actualmente, no se observa trombos en rama interlobar derecha ni en ramas segmentarias de la língula. Persisten algunos trombos lineales subsegmentarios en língula y lóbulos inferiores. Arteria pulmonar a nivel de bifurcación de calibre normal, mide 28 mm. Cámaras cardiacas de tamaño conservado, en particular, hay disminución de tamaño de las cavidades derechas respecto a estudio previo y relación VD/VI menor de 1. Aorta de trayecto y calibre normales. No se observa dilatación de las arterias bronquiales. No se observan linfonodos mediastínicos aumentados de tamaño. Árbol traqueal y bronquial principal permeable. No se observan imágenes de condensación ni nódulos pulmonares mayores a 3 mm. Tenue patrón de atenuación en mosaico pulmonar bilateral. Escasas imágenes de enfisema centroacinar. No se observa derrame pleural ni pericárdico. Pequeña hernia diafragmática posterior derecha con contenido adiposo.

Impresión:
Hallazgos compatibles con tromboembolismo pulmonar crónico según lo descrito, con repermeabilización completa de arteria interlobar y ramas segmentarias singulares y persistencia de trombos en lóbulo medio y lóbulos inferiores. Mínimo enfisema pulmonar.